Tomografía computada de tórax

Hallazgos:
Árbol traqueo-bronquial principal permeable. Pulmones adecuadamente insuflados, sin imágenes de condensación. Pequeña atelectasia subsegmentaria basal derecha. Nódulo solido de 3 mm (imagen 76) de diámetro en su eje mayor en el segmento anterior del LSD, de naturaleza indeterminada.. Nódulo solido de 2 mm (imagen 101) de diámetro en el eje mayor en segmento superior LID, de naturaleza indeterminada. Superficies pleurales y pericardio sin alteraciones. Corazón de tamaño normal. Grandes vasos mediastínicos de trayecto y calibre normales. Escasas calcificaciones parietales en arco aórtico y aorta descendente. No se observan linfonodos mediastínicos aumentados de tamaño. Esqueleto torácico sin lesiones traumáticas ni infiltrativas evidentes.

Impresión:
Dos nódulos pulmonares derechos de naturaleza indeterminada..